TC de tórax
Hallazgos: Se obtiene contraste adecuada de la arteria pulmonar y sus ramas. No se observa defecto de llene sugerente de trombo. El tronco de la arteria pulmonar se observa de calibre dentro de rangos normales. Cámara cardíaca de tamaño normal. Relación ventrículo derecho - ventrículo izquierdo menor a 1. Enfermedad pulmonar difusa bilateral de distribución preferentemente cortical caracterizada por densidades reticulares intra lobulillares y bronquiolectasias por tracción y escasas zonas de panalización. No se observa foco de condensación. No se observa derrame pleural. Placas calcificadas de las paredes áorticas.
Impresión: Examen negativo para trombo embolismo pulmonar. Enfermedad pulmonar difusa con elementos de fibrosis, cuyo patron es compatible con UIP o NSIP fibrosa